Tomografía computada de tórax

Hallazgos:
Vía aérea principal permeable. No se identifica focos de condensación ni nódulos pulmonares de aspecto sospechoso. Superficies pleurales y pericardio sin alteraciones. Corazón de tamaño normal. Grandes vasos mediastínicos de calibre y trayecto conservado. No se observa linfonodos mediastínicos ha aumentado de tamaño. Esqueleto torácico sin evidencia de lesiones infiltrativas. Hemangiomas de los cuerpos vertebrales de T8 y T9. Imagen nodular en el tejido mamario derecho de aproximadamente 18 mm.

Impresión:
Imagen nodular mamaria derecha, inespecífica, se sugiere estudiar dirigidamente. Resto del estudio sin hallazgos significativos.